INFORME DE TC DE TÓRAX
HALLAZGOS: Reservorio de quimioterapia en región pectoral izquierda con extremo distal en vena cava superior. Barra de fijación columna lumbar. Arbol tráqueo bronquial principal permeable. Masa en lóbulo superior derecho de mayor tamaño respecto a examen previo (actualmente mide 5.24 cm. y previamente 4.7 cm.). Engrosamiento focal nodular pleural izquierdo de 8 mm. a nivel del segmento superior del lóbulo inferior izquierdo. Persisten nódulos calcificados descritos en examen anterior sin cambios. Enfisema centro-lobulillar de predominio en lóbulo superior sin cambios. No se observa derrame pleural ni neumotórax. Linfonodo paratraqueal derecho levemente aumentado de tamaño, sin cambios. Corazón de tamaño normal. No se observa derrame pericárdico. En ventana ósea no se observan lesiones focales evidentes.
IMPRESIÓN: Control de cáncer pulmonar con aumento del tamaño respecto a examen previo. Engrosamiento focal pleural izquierdo no visualizado en exámenes previos.